INFORME DE TC DE TÓRAX
HALLAZGOS: Vía aérea principal permeable. Engrosamiento de las paredes bronquiales principalmente en los lóbulos inferiores. Engrosamiento intersticial intralobulillar subpleural basal derecho, de predominio posterior. Opacidades en vidrio esmerilado bibasales, mayor a derecha. En el segmento basal posterior del lóbulo inferior derecho se identifica banda densa y gruesa, de aspecto cicatricial, sin cambios. Atelectasias subsegmentarias bibasales. En el segmento anterior del lóbulo superior derecho se observa una opacidad nodular en vidrio esmerilado de 9 mm (imagen 143). No observo derrame pleural. Grandes vasos mediastínicos de trayecto y calibre conservados. Corazón de tamaño normal. Linfonodos mediastínicos menores de 10 mm. Reservorio en pared torácica anterior izquierda con catéter con extremo en aurícula derecha. Filtro en vena cava inferior. Imágenes hipodensas hepáticas, de aspecto quístico, la mayor de 29 mm en el segmento II, sin cambios. Quiste renal izquierdo de 20 mm, sin cambios. Alteración difusa de la densidad del esqueleto torácico, con áreas osteolíticas, aplastamientos vertebrales múltiples y fractura de aspecto antiguo del cuerpo del esternón. Cemento en cuerpos vertebrales dorsales medios.
IMPRESIÓN: Cambios inflamatorios de la vía aérea. Mínimo retículo y vidrio esmerilado basal derecho, inespecífico, con mayor probabilidad inflamatorio. Nódulo subsólido en el lóbulo superior derecho. Resto del estudio sin cambios significativos.